Informe de TC de tórax
Hallazgos: Examen muy limitado por artefacto de movimiento respiratorio, continuo durante la adquisición. Tráquea y bronquios principales permeables, contenido espumoso-mucoso ocupando parcialmente el lumen de la tráquea y ambos bronquios principales, con ocupación prácticamente completa a nivel de la bifurcación lobar para el lóbulo inferior derecho. Pequeños focos de consolidación peribronquiales, en lóbulo superior derecho y opacificación completa del lóbulo inferior derecho, con aspecto de condensación y atelectasia asociada. Atelectasia pasiva de segmentos basales del lóbulo inferior izquierdo y pleural bilateral laminar. Corazón y vasos del mediastino de calibre y trayecto normal, ganglios aumentados de tamaño en ubicación subcarinal y paratraqueal. Calcificaciones de arco aórtico. Tiroides de densidad heterogénea.
Impresión: Hallazgos consistentes con una neumonía multifocal. Contenido mucoso en la vía aérea con ocupación de bronquios segmentarios en ambos lóbulos inferiores. Mínimo derrame pleural bilateral. Ateromatosis aorto coronaria.